Tomografía computada de tórax

Descripción de hallazgos:
Árbol traqueo-bronquial principal permeable. Pulmones sin imágenes de condensación. Pequeño nódulo de 5 mm en el segmento apicoposterior del LSI (imagen 101). No se observa nódulos sospechosos. Leve enfisema centrolobulillar de predomino el los lóbulos superiores. Dilatación bronquiolar, bandas parenquimatosas y engrosamiento pleural apical derecho, de aspecto secuelar. Superficies pleurales y pericardio sin alteraciones. Corazón de tamaño normal. Grandes vasos mediastínicos de calibre y trayecto normales. Ateromatosis cálcica del arco aórtico y troncos supraaórticos. No se observa linfonodos mediastínicos mayores de 10 mm. Linfonodos prevasculares derechos de 9 mm, inespecíficos. Espondilosis e hipercifosis dorsal y nódulos de Schmörl multisegmentarios. Esqueleto torácico sin lesiones destructivas. Nódulos tiroideos hipodensos bilaterales, el mayor a derecha de 10 mm.

Impresión:
Leve enfisema pulmonar. Nódulos tiroideos. Ateromatosis aórtica.